Hallazgos: Vía aérea central permeable. Extensas opacidades en vidrio esmerilado de predominio periférico que comprometen todos los lóbulos pulmonares, con focos condensantes hacia el aspecto posterior de lóbulos inferiores y, en menor medida, en língula y lóbulos superiores. Algunos de ellos se asocian a engrosamiento septal tenue dando el aspecto de empedrado, especialmente en lóbulos superiores. No se observa nódulos sospechosos en el parénquima evaluable. Superficies pleurales y pericardio sin alteraciones. Corazón de tamaño normal. Grandes vasos mediastínicos de trayecto y calibre conservado. Dos pequeñas adenopatías hiliares derechas de hasta 8 mm, de aspecto reactivo. No se observa adenopatías mediastínicas. No se identifica lesiones óseas destructivas.
Impresión diagnóstica: Hallazgos pulmonares altamente sugerentes de Neumonía por COVID 19.